INFORME DE TC DE TÓRAX
HALLAZGOS: Árbol traqueo-bronquial principal permeable. Discreta dilatación cilíndrica de bronquios segmentarios y distales , especialmente en lóbulos inferiores. Han desaparecido en su totalidad las opacidades de relleno alveolar multifocales descritas en el examen previo. Leve enfisema de predominio centrolobulillar y en lóbulos superiores. Superficies pleurales y pericardio sin alteraciones. Corazón de tamaño normal. Ateromatosis calcificada aortica, vasos supraaórticos y arterias coronarias. Grandes vasos mediastínicos de trayecto y calibre normales. No se observan linfonodos mediastínicos mayores a 10 mm. Esqueleto torácico sin lesiones traumáticas ni infiltrativas evidentes.
IMPRESIÓN: Resolución de los focos de relleno alveolar descritos en estudio previo. Leve enfisema pulmonar, discretas bronquiectasias según lo descrito. Ateromatosis aortica severa.